Informe de TC de tórax
Hallazgos: Examen técnicamente adecuado, con buena opacificación de la arteria pulmonar y sus ramas. No se observan defectos de llene en el árbol arterial pulmonar que sugieran trombos. Tronco de la arteria pulmonar de 43 mm de diámetro, sin causa obstructiva arterial evidente en arterias principales, segmentarias o subsegmentarias. Cámaras cardíacas derechas de tamaño aumentado con predominio de la aurícula derecha, que desplaza el septo interauricular. Relación VD/VI > 1, sin desplazamiento del septo interventricular. Dilatación de la vena cava superior e inferior. El resto de los grandes vasos mediastínicos son de calibre y trayecto habituales. Placas de ateroma en la pared aórtica. Amputación proximal de los bronquios segmentarios y del bronquio lingular del LSI. El resto del árbol traqueo-bronquial principal es de aspecto habitual. Leve engrosamiento bronquial segmentario y subsegmentario bilateral en ambos lóbulos inferiores y en el LSI. Campo pulmonar izquierdo de menor volumen, con cambios post-quirúrgicos de lobectomía superior izquierda y ascenso del hemidiafragma ipsilateral. Opacidades en vidrio esmerilado bilaterales mayores a derecha y hacia las bases, con patrón en mosaico, que se asocia a menor representación de los vasos en las áreas de menor densidad. Leve engrosamiento de septos interlobulillares en las regiones basales. Algunos nódulos periféricos centrilobulillares agrupados en el lóbulo superior derecho y en el LII de hasta 5 mm. No se observan adenopatías hiliares o mediastínicas. No se observa derrame pleural. No se observan lesiones óseas torácicas traumáticas o destructivas
Impresión: Examen sin hallazgos sugerentes tromboembolismo pulmonar. Signos de hipertensión pulmonar crónica, con sobrecarga de las cámaras cardíacas derechas. Se asocian elementos compatibles con leve edema pulmonar intersticial mayor a derecha. Patrón de atenuación en mosaico puede estar en contexto de hipertensión pulmonar y eventualmente cambios obstructivos de la vía aérea. Cambios post quirúrgicos de lobectomia superior izquierda.